Informe de TC de tórax
Descripción de hallazgos: Árbol traqueo-bronquial principal permeable. No se observa focos de condensación. Persisten nódulos pulmonares bilaterales, sin cambios en número ni tamaño. No se observa derrame pleural. Leve derrame pericárdico, sin cambios significativos. Corazón de tamaño normal. Grandes vasos mediastínicos de calibre y trayecto conservados. No se observa linfonodos mediastínicos mayores a 10 mm de diámetro. Esqueleto torácico sin lesiones destructivas ni infiltrativas.
Impresión diagnóstica: Pequeños nódulos pulmonares bilaterales de naturaleza indeterminada, sin cambios. Leve derrame pericárdico, sin variaciones.